TOMOGRAFÍA COMPUTADA DE TÓRAX
HALLAZGOS: Artefacto por movimiento respiratorio. Vía aérea principal permeable. Leve dilatación bronquial cilíndrica en los lóbulos inferiores. Bandas atelectásicas bibasales. No se observa focos de condensación ni nódulos pulmonares de carácter sospechoso. No se observa derrame pleural. Grandes vasos mediastínicos permeables y de calibre conservado. Se han resuelto prácticamente todos los trombos descritos en examen previo, persistiendo sólo un defecto central en la arteria pulmonar para el segmento basal posterior del lóbulo inferior derecho. Placas de ateroma calcificadas parietales aórticas. Corazón de tamaño normal. Fina calcificación del anillo mitral. No se observa adenopatías. Reservorio quimioterapia en región pectoral izquierda, con extremo distal de catéter en vena cava superior. No se observa lesiones óseas traumáticas o destructivas. Nódulo parcialmente calcificado mamario derecho, de 10 mm.
IMPRESIÓN DIAGNÓSTICA: Bandas atelectásicas bibasales. Resolución de gran parte de los trombos pulmonares. Ateromatosis aórtica. Bronquiectasias cilíndricas bibasales.